TC de tórax

Hallazgos:
Examen limitado en su interpretación por artefacto de movimiento del paciente. En estas condiciones no se observan hallazgos sugerentes de trombos hasta el nivel segmentario. Tronco de la arteria pulmonar de calibre conservado, mide 20 mm. Cámaras cardíacas de tamaño normal, con relación ventrículo derecho / ventrículo izquierdo menor a 1. Grandes vasos mediastínicos de calibre y trayecto conservado. Ateromatosis de vasos supraaórticos, aórticos y coronarios. Superficies pericárdicas sin alteraciones. No se observan linfonodos mediastínicos aumentados de tamaño. Árbol tráqueo bronquial principal permeable. Atelectasias basales subsegmentarias. No se observan focos de condensación ni nódulos pulmonares > a 4 mm. Leve anterolistesis de cuerpo vertebral dorsal D2 sobre D3 Esqueleto torácico sin lesiones traumáticas ni infiltrativas evidentes. Sonda enteral con extremo distal en cavidad gástrica.

Impresión diagnóstica:
Examen limitado, sin evidentes signos tromboembolismo pulmonar. Ateromatosis aórtica y coronaria.